HALLAZGOS:
Artefacto por movimiento respiratorio, lo que degrada la calidad de la imagen. Árbol traqueobronquial principal permeable. Pulmones hipoinsuflados. Opacidad nodular en el segmento apical de 5 mm (imagen 27), sin cambios con respecto a examen previo. Algunas bronquiectasias en segmento anterior del LSD e inferiores bilaterales, sin cambios. Atelectasia parcial y banda atelectásica subsegmentaria basal izquierda sin cambios. Corazón aumentado de tamaño, con aumento de la relación del VD/VI mayor a 1 y crecimiento de aurícula derecha. Aumento de calibre del tronco de la arteria pulmonar, hasta 39 mm, y de sus ramas, con relación arteria pulmonar/aorta ascendente mayor a 1. No se observan defectos de llene centrales ni periféricos en las ramas de la arteria pulmonar en este estudio no dirigido. No se observa dilatación de arterias bronquiales. Ateromatosis cálcica aórtica y de vasos supra aórticos. No se observan linfonodos mediastínicos aumentados de tamaño. Tiroides aumentada de tamaño, sin cambios. Ha disminuido el enfisema de partes blandas, siendo evidente solo en la región cervical izquierda. Se ha instalado un catéter venoso central yugular derecho con extremo distal insinuado en aurícula derecha. Sonda enteral con extremo distal infradiafragmático. Esqueleto toráxico sin lesiones traumática sin destructivas.

IMPRESIÓN:
Hallazgos compatibles con hipertensión pulmonar. Escasas bronquiectasias bilaterales sin cambios. Ateromatosis cálcica aórtica y de vasos supra aórticos. Tiroides aumentada de tamaño.